TC DE TÓRAX

ANTECEDENTES CLÍNICOS:
Dolor torácico + Disnea. Probable TEP.

HALLAZGOS:
Examen técnicamente adecuado, con buena opacificación de la arteria pulmonar y sus ramas. No se observa defectos de llene el árbol arterial pulmonar compatible con trombos. Tronco de la arteria pulmonar de 26 mm de diámetro. Cardiomegalia a expensas del VI, con relación VD/VI < 1. Grandes vasos mediastínicos de calibre conservado. Ateromatosis parcialmente calcificada del arco aórtico, de la aorta descendente y de las arterias coronarias. Adenopatía paratraqueal inferior derecha de 15 mm de eje menor, sin cambios. Superficies pleurales y pericardio sin alteraciones. Derrame pleural laminar derecho, menor que en examen previo. Árbol traqueo-bronquial principal permeable. Adquisición en espiración. No se identifica focos de condensación ni nódulos. Discreto engrosamiento septal y del intersticio axial, de mayor cuantía hacia las bases, ya presentes en estudio previo. Leve enfisema paraseptal sin cambios. Secuelas de fractura del aspecto lateral del octavo y noveno arco costal derecho. Pequeña hernia hiatal. Hernia de la línea media supraumbilical con defecto de 36 mm y protrusión de tejido adiposo al saco herniario.

IMPRESIÓN DIAGNÓSTICA:
Examen sin evidencias de TEP. Signos de edema pulmonar. Enfisema pulmonar leve. Dilatación del VI. Hernia hiatal y hernia de la línea media supraumbilical. Ateromatosis aortocoronaria.